Informe de TC de tórax
Hallazgos: Tráquea y bronquios principales permeables, de calibre conservado. Parénquima pulmonar de estructura normal, sin focos de condensación. Se observan tres nódulos de aspecto sólido, calcificados, en el segmento superior del lóbulo inferior derecho, língula y segmento superior del lóbulo inferior izquierdo, que miden hasta 3 mm. No se observa derrame pleural. Grandes vasos de calibre y trayecto normales. Corazón de tamaño conservado. Pericardio sin alteraciones. Linfonodos mediastínicos e hiliares sin alteraciones.
Impresión: Pequeños nódulos pulmonares calcificados de aspecto benigno.